INFORME DE TC DE TÓRAX

HALLAZGOS:
Vía aérea principal permeable. Discreta dilatación bronquial cilíndrica bibasal. No se observa focos de condensación. Enfisema pulmonar paraseptal sustancial. Banda pleuroparenquimatosa en el segmento anterior de lóbulo superior izquierdo, de aspecto residual. Tenue opacidad en vidrio esmerilado en el segmento basal posterior del lóbulo inferior izquierdo. No se observa derrame pleural. Hernias diafragmáticas posteriores bilaterales con contenido adiposo. Grandes vasos mediastínicos de calibre conservado. Calcificaciones parietales aórticas y en el origen de los troncos supraaórticos. Corazón de tamaño normal. Leve derrame pericárdico. Calcificaciones en arterias coronarias. No se observan adenopatías. Hernia hiatal por deslizamiento, con fondo gástrico ascendido al tórax. Sin lesiones óseas de carácter agresivo. Focos de enostosis humerales derechos y en el esternón.

IMPRESIÓN DIAGNÓSTICA:
Leve derrame pericárdico. Tenue vidrio esmerilado basal posterior izquierdo, pudiera ser de origen inflamatorio. Enfisema pulmonar. Hernia hiatal. Ateromatosis aortocoronaria.